Descripción de hallazgos: Se logra adecuado contraste a nivel de arteria pulmonar y ramas segmentarias. No se observan defectos de llene sugerentes de trombos. Arteria pulmonar a nivel de la bifurcación de calibre aumentado, mide 30 mm. Corazón aumentado de tamaño, sin desviación de septo y con relación VD/VI menor a 1. Grandes vasos mediastínicos de trayecto y calibre normal. Ateromatosis cálcica aortica. Árbol tráqueo-bronquial principal permeable. Condensaciones atelectásicas bibasales mayor a derecha. Derrame pleural bilateral mayor a derecha. No se observa linfonodos mediastínicos aumentados de tamaño. Pequeñas burbujas en mediastino y enfisema subcutáneo en relación a suturas de esternotomía.
Impresión: Examen negativo para tromboembolismo pulmonar. Derrame pleural bilateral con atelectasias pasivas bilaterales. Signos de hipertensión pulmonar.